Descripción de hallazgos:
Árbol traqueobronquial principal permeable. Algunas zonas de enfisema centrolobulillar en lóbulo superior derecho. No se observan focos de condensación o nódulos sospechosos. Placas pleurales izquierdas, la más evidente de ellas en relación al segmento anterior del lóbulo superior izquierdo (imagen 120). Bandas atelectásicas subsegmentarias lingular, de LM y basales posteriores bilaterales. Corazón de tamaño normal. Grandes vasos mediastínicos de trayecto y calibre conservado. No se observan linfonodos mayores de 10 mm. Ganglio paracardíaco aumentado de densidad, mide 6 mm. Lesión esclerótica de la octava costilla derecha y de la séptima izquierda. Lesión esclerótica de 26 mm en el cuerpo vertebral L1 ya visualizada.

Impresión diagnóstica:
Lesión óseas escleróticas que impresionan metastásicas. Placas pleurales que pueden estar en contexto de exposición al asbesto. Enfisema pulmonar leve.